Tomografía computada de tórax

Hallazgos:
Árbol tráqueo-bronquial principal permeable. Respecto a examen previo, persisten opacidades reticulares asociadas a bronquiolectasias por tracción, de predominio periférico y con leve gradiente craneocaudal. No se observa panalización como rasgo predominante. Tenues imágenes micronodulares pulmonares en los lóbulos superiores. Algunos focos de vidrio esmerilado y áreas de atenuación en mosaico, de predominio en lóbulos inferiores, sin variaciones. Algunos nódulos pulmonares de hasta 5 mm, sin cambios. No se observa derrame pleural ni neumotórax. Material de sutura en la periferia del pulmón derecho. Grandes vasos mediastínicos de trayecto y calibre normales, con algunas placas de ateroma calcificadas parietales aórticas. Corazón de tamaño normal. Dispositivo marcapaso con electrodos situados en aurícula y ventrículo derechos que producen artefacto metálico, lo que degrada la calidad de la imagen. No se observa linfonodos mediastínicos aumentados de tamaño. Fractura consolidada en el tercer arco costal anterior derecho. Clips metálicos en las partes blandas de la pared torácica izquierda.

Impresión:
Enfermedad pulmonar difusa con elementos de fibrosis con patrón inconsistente con UIP, sin variaciones respecto a examen previo. Pequeños nódulos pulmonares bilaterales de naturaleza indeterminada, sin cambios.